Tomografía computada de tórax
Hallazgos: Árbol tráqueo-bronquial permeable. Pequeños nódulos pulmonares, el mayor de 6mm, en el pulmón derecho sin cambios respecto a su tamaño. Superficies pleurales y pericárdicas normales. Corazón de tamaño normal. Grandes vasos mediastínicos de trayecto y calibre normal. No se observan linfonodos mediastínicos aumentados de tamaño. No se observan lesiones óseas traumáticas ni destructivas.
Impresión: Nódulos pulmonares sin cambios respecto a exámenes previos.